HALLAZGOS:
Artefacto por movimiento respiratorio y adquisición en espiración, lo que degrada la calidad de imagen. Adecuado contraste de la arteria pulmonar y sus ramas. No se observa defectos de llene sugerentes de trombos de tipo agudo ni crónico. Aumento de calibre del tronco de la arteria pulmonar, mide 36 mm, también están dilatadas sus ramas principales, la vena cava inferior y las venas suprahepáticas. Corazón aumentado de tamaño, especialmente por crecimiento de las aurículas. Calcificación del anillo mitral. No se observa derrame pericárdico. Calcificaciones parietales aórticas y en el origen de los troncos supraaórticos. Linfonodos mediastínicos paratraqueales superiores izquierdos, paratraqueales inferiores derechos e hiliares derechos aumentados de tamaño hasta 13 mm, algunos calcificados. Derrame pleural laminar derecho. Vía aérea principal permeable, con algunas secreciones en la carina. Engrosamiento bronquial. No se observa focos de condensación. Bandas atelectásicas bibasales. Leve engrosamiento septal liso bilateral. Tenue patrón de atenuación en mosaico pulmonar bilateral. Imagen quística aérea de 23 mm en el segmento basal lateral del lóbulo inferior derecho, inespecífica. Pequeño nódulo pulmonar sólido de 3 mm en el segmento anterior del lóbulo superior izquierdo (imagen 108). Marcapasos en región pectoral izquierda, con extremos de electrodos en aurícula y ventrículo derechos. No se observa lesiones óseas destructivas o traumáticas. Algunos signos de daño hepático crónico.

IMPRESIÓN:
Sin evidencias de tromboembolismo pulmonar. Signos de hipertensión pulmonar. Cardiomegalia y algunos signos de edema pulmonar. Pequeñas adenopatías mediastínicas e hiliares derechas, inespecíficas. Derrame pleural laminar derecho. Ateromatosis aórtica.